Tomografía computada de tórax
Hallazgos: Vía aérea principal permeable. No se observa focos de condensación. Algunos nódulos pulmonares en el lóbulo inferior izquierdo, que no han variado significativamente en número ni tamaño, el mayor de 9 mm en el segmento basal anteromedial (imagen 238). Tampoco ha variado un nódulo sólido de 9 mm peribroncovascular en el lóbulo medio (imagen 208). Cambios postquirúrgicos en el lóbulo inferior derecho. Trazas de enfisema centrolobulillar. Líquido pleural laminar residual derecho. Grandes vasos mediastínicos de calibre normal. Corazón de tamaño normal, no se observa derrame pericárdico. No se identifica adenopatías. Calcificación puntiforme mamaria izquierda. Imágenes escleróticas de aspecto no agresivo en la apófisis espinosa de T2 y en el séptimo arco costal derecho. Algunas imágenes hipodensas en cuerpos vertebrales y arcos costales, inespecíficas, que no han variado.
Impresión: Nódulos pulmonares estables.